Antecedentes: Neumonía multifocal. Ventilación mecánica invasiva. Tabaquismo. OH crónico.
Descripción de hallazgos: Vía aérea principal permeable. Tubo traqueal a 48 mm de la carina. Múltiples focos de condensación y de relleno alveolar bilaterales, con mayor compromiso de ambos lóbulos inferiores. Hacia las zonas superiores los focos de condensación muestran predominio peribronquial. Algunas áreas del lóbulo inferior derecho muestran escaso realce con el uso de contraste. También existen opacidades centrolobulillares y en vidrio esmerilado de mayor cuantía en la língula y lóbulo medio. Leve enfisema centroacinar bilateral. Bronquiectasias en segmento posterior del lóbulo superior derecho. No se observa derrame pleural significativo. Derrame pericárdico moderado a severo, con un espesor de 22 mm (densidad entre 20 - 30 UH). Corazón de tamaño normal. Tenues calcificaciones en vasos coronarios. Grandes vasos mediastínicos de trayecto conservado. El tronco arteria pulmonar mide 24 mm. Ateromatosis mixta aórtica y de troncos supraaórticos, estos últimos elongados. Linfonodos mediastínicos menores de 10 mm. No se observan lesiones infiltrativas en el esqueleto torácico. Disminución de altura de un cuerpo vertebral lumbar alto, con aparente fractura de su plataforma superior. Vía venosa yugular derecha con extremo distal en vena cava superior. Sonda enteral cursando por esófago con extremo distal infradiafragmático.
Impresión: Focos de condensación y relleno alveolar multilobular, de aspecto infeccioso. Moderado - severo derrame pericárdico. Leve enfisema. Ateromatosis aortocoronaria y de vasos supraaórticos.